TC de tórax
Hallazgos: Árbol traqueo-bronquial principal permeable. Nódulo de 3 mm en el segmento apical del LSD (imagen 34). Nódulo de 5 mm en el segmento basal lateral del LID (imagen 96). No se observan nódulos sospechosos. Banda parenquimatosa densa en lóbulo inferior izquierdo. Banda atelectásica subsegmentaria derecha. Superficies pleurales y pericardio sin alteraciones. Corazón de tamaño normal. Aorta y grandes vasos supraaórticos elongados, de calibre normales. Ateromatosis de arterias coronarias. No se observan linfonodos mediastínicos aumentados de tamaño. Linfonodos axialres derechos levemente aumentados de tamaño. Esqueleto torácico sin lesiones traumáticas ni infiltrativas evidentes.
Impresión diagnóstica: Pequeños nódulos pulmonares de naturaleza indeterminada. Ateromatosis aórtica y de arterias coronarias.